TC DE TÓRAX
HALLAZGOS: Tráquea y bronquios permeables y de calibre normal. No se observan focos de condensación. Opacidades lineales de aspecto hipoventilatorio posterior basal bilateral. No se observa derrame pleural o neumotórax. Grandes vasos de configuración y calibre normal. Corazón de tamaño normal. Linfonodos hiliares y mediastínicos sin alteraciones. Pequeño traqueocele derecho no mayor de 1 cm. No se observan signos de lesiones óseas ni colecciones en la pared torácica.
IMPRESIÓN: Examen sin hallazgos significativos.